Antecedentes clínicos de hemoptisis en control. Se dispone tomografía computada del 10 de noviembre del 2018 para comparar. Asma en tratamiento. Baciloscopia negativa. Hallazgos. Tráquea y bronquios principales permeables. Atelectasias y bronquiectasias segmentarias en lóbulo medio y língula. Múltiples nódulos centrolobulillares, patrón de árbol en brote y tapones mucosos pulmonares bilaterales. El compromiso ha disminuido en algunos sectores y en otros se evidencia leve aumento. Se ha agregado nódulo pulmonar irregular de 6 mm en segmento posterior del lóbulo superior derecho. Leve mosaico perfusión difuso. Corazón de tamaño y configuración normales. Aorta y arteria pulmonar de calibre normal. Placa de ateroma calcificada en el cayado. Pequeña placa calcificada en tronco braquiocefálico. Persisten adenopatías prevasculares de 8 y 9 mm. Adenopatías aisladas de 10 mm en ambos hilios pulmonares. Linfonodo paraaórtico izquierdo y subaórticos de 7 mm, de carácter inespecífico. No han variado respecto del control previo. Pequeña hernia hiatal por deslizamiento. No se identifican lesiones óseas destructivas.
Impresión diagnóstica: Bronquiolitis exudativa de evolución dispar ( regresión en algunas áreas y aumento en otras) con compromiso predominante en lóbulo medio y língula. Considerar la posibilidad de Mycobacteria no TBC